Tomografía computada de tórax

Hallazgos:
Árbol traqueo-bronquial principal permeable. Cambios postquirúrgicos y suturas en ambos campos pulmonares. Nódulos pulmonares (3) sin cambios significativos de tamaño respecto a estudio previo, el mayor de ellos en el lóbulo superior derecho, mide 7 mm (imagen 114). No han aparecido nuevos nódulos. No se observan imágenes de condensación. Corazón de tamaño normal. Grandes vasos mediastínicos de calibre y trayecto conservados. No se observa linfonodos mediastínicos mayores a 10 mm. Pequeñas imágenes cistoídeas en cuerpos vertebrales dorsales, que no han variado respecto a estudios previos. Cambios postquirúrgicos conocidos en la región cervical izquierda. No se visualiza la vena yugular izquierda.

Impresión:
Nódulos pulmonares estables. Cambios postquirúrgicos en ambos campos pulmonares.